TOMOGRAFÍA COMPUTADA DE TÓRAX
DESCRIPCIÓN DE HALLAZGOS: Árbol tráqueo-bronquial principal permeable, con engrosamiento difuso de las paredes bronquiales y algunas impactaciones mucosas en la vía aérea distal. Focos de condensación que comprometen los segmentos basales del lóbulo inferior izquierdo y la língula y otros pequeños focos de relleno alveolar periféricos en los segmentos apical de lóbulo superior derecho y basales anterior y posterior del lóbulo inferior derecho. Nódulos centrolobulillares en lóbulos superior e inferior derechos, língula y lóbulo inferior izquierdo. No se observa neumotórax. Derrame pleural laminar bilateral. Pericardio sin alteraciones. Corazón de tamaño normal. Aorta y arteria pulmonar de calibre y trayecto normales. No se observa linfonodos mediastínicos mayores de 10 mm. Esqueleto torácico sin lesiones traumáticas ni infiltrativas evidentes. Leve cantidad de líquido libre peritoneal en el saco menor.
IMPRESIÓN: Condensaciones y nódulos centrolobulillares bilaterales, con mayor compromiso del lóbulo inferior izquierdo, de probable etiología infecciosa. Derrame pleural laminar bilateral.